INFORME DE TC DE TÓRAX
HALLAZGOS: Árbol traqueo-bronquial principal permeable. No se observa focos de condensación. Múltiples nódulos pulmonares bilaterales de distribución aleatoria, el de mayor tamaño en el lóbulo inferior izquierdo de 10 mm, y otro en el lóbulo medio de 7 mm, de similar tamaño respecto a estudio previo. Superficies pleurales del pericardio sin alteraciones. Dilatación de la aorta ascendente, la cual presenta un diámetro máximo de 41 mm. Ateromatosis cálcica de la aorta descendente. Calcificación de vasos coronarios. Catéter venoso con extremo en vena yugular interna derecha. Corazón de tamaño normal. Linfonodos mediastínico de tamaño normal. Esqueleto torácico sin lesiones traumáticas ni destructivas.
IMPRESIÓN: Múltiples nódulos pulmonares bilaterales compatibles con implantes secundarios, estables en tamaño respecto a estudio previo. Dilatación de la aorta torácica. Ateromatosis aorto-coronaria. Catéter venoso en vena yugular derecha.